Tomografía computada de tórax

Hallazgos:
Tráquea y bronquios principales permeables. No se observan focos de condensación. Fino retículo subpleural de predominio en basal y asociado a opacidades en vidrio esmerilado, de similar extensión respecto a estudio previo, aunque en este control el vidrio esmerilado muestra menor densidad. No se observa panal ni bronquiectasias por tracción. Nódulos pulmonares sólidos menores de 4 mm en el segmento apicoposterior de lóbulo superior izquierdo (imagen 60) y en segmento basal medial del lóbulo inferior derecho (imagen 249), sin cambios significativos. Corazón de tamaño normal. No se observa derrame pleural ni pericárdico. Grandes vasos mediastínicos de trayecto y calibre normales. Linfonodos mediastínicos de tamaño normal. Esqueleto torácico sin lesiones de agresivas evidentes.

Impresión:
Signos de enfermedad pulmonar intersticial inicial, estable. Pudiera estar en relación a colagenopatía conocida. Nódulos pulmonares inespecíficos, sin cambios.